Tomografía computada de tórax
Descripción de hallazgos: Árbol traqueo-bronquial principal permeable. Múltiples opacidades parenquimatosas en vidrio esmerilado, en todos los lóbulos pulmonares, algunas redondeadas, de predominio periférico y peribroncovasculares, asociado a focos de condensación mayor hacia ambas bases. No se observa derrame pleural. Corazón de tamaño normal. Superficie pericárdica sin alteraciones. Grandes vasos mediastínicos de calibre conservado. Arco aórtico bovino como variante anatómica. Adenopatía subcarinal y subaórtica de hasta 10 mm. En el esqueleto torácico no se observan lesiones óseas destructivas. Densidad hepática disminuida en forma difusa.
Impresión: Neumopatía multifocal, con hallazgos altamente sugerentes de neumonía por COVID 19. Adenopatías mediastínicas, aspecto reactivo. Esteatosis hepática.